TOMOGRAFÍA COMPUTADA DE TÓRAX

HALLAZGOS:
Tráquea y bronquios principales permeables. No se identifican condensación ni nódulos. No se observa derrame pleural. Corazón de tamaño normal. Pericardio sin alteraciones. No se aprecia linfonodos mediastínicos aumentados de tamaño. En el espacio pre vascular se identifica el tejido tímico aumentado de tamaño para la edad. Grandes vasos mediastínicos de calibre conservado, permeables. El tronco de la arteria pulmonar mide 20 mm. Nódulo tiroideo izquierdo, hipodenso de bordes parcialmente calcificado en anillo, que mide 14 mm. En el segmento hepático VII - VIII se identifica una lesión focal hiper vascular de 54 mm de diámetro máximo. En los cortes más caudales se identifica una lesión sólida en el tercio inferior del riñón izquierdo que realza en fase arterial y que mide 2 mm. No se identifica lesiones óseas destructivas

IMPRESIÓN:
Nódulo sólido renal izquierdo, de aspecto neoplásico. No se observa evidencias de diseminación macroscópica intratorácica. Nódulo tiroideo izquierdo. Lesión focal en el segmento hepático VII - VIII, que puede corresponder a una hiperplasia nodular focal. Requiere caracterización con TC de abdomen y pelvis trifásico.